Tomografía computada de tórax
Descripción de hallazgos: Aorta torácica de calibre y trayecto conservados en todos sus segmentos. Extensa ateromatosis cálcica a nivel del arco aórtico y arterias coronarias. No se observan áreas de disección ni dilataciones anueurismáticas. Tronco de la arteria pulmonar de 27 mm de diámetro. Corazón de tamaño normal. No se observa derrame pericárdico. Calcificación de anillos Linfonodos mediastínicos de tamaño normal. Superficies pleurales sin alteraciones. Árbol traqueo-bronquial principal permeable. Pulmones adecuadamente insuflados, sin imágenes de condensación ni nódulos. Se observa engrosamiento del intersticio axial peribroncovascular bilateral, con leve engrosamiento cisural. Se observan fenómenos hipoventilatorios basales bilaterales. Nódulos tiroídeos bilaterales. Incidentalmente a nivel del abdomen se observa disminución del grosor cortical renal bilateral. Ateromatosis cálcica de aorta abdominal con estenosis significativa a nivel de la emergencia del tronco celíaco.
Impresión: Engrosamiento del intersticio pulmonar axial peribroncovascular bilateral y periferico que puede estar en contexto de congestión pulmonar. Extensa ateromatosis cálcica de la aorta y de arterias coronarias. Estenosis significativa a nivel del tronco celíaco y mesenterica superior. No hay signos sugerentes de síndrome aortico agudo toracico. Signos de nefropatía cónica. Nódulos tiroídeos bilaterales que se sugiere estudiar con ultrasonido.